INFORME DE TC DE TÓRAX
HALLAZGOS: Se logra adecuado contraste a nivel de arteria pulmonar y ramas segmentarias. No se observan defectos de llene sugerentes de trombos. Arteria pulmonar a nivel de la bifurcación de calibre normal. Resto de grandes vasos mediastínicos de trayecto y calibre normal. Cámaras cardiacas de tamaño normal, sin desviación de septo y con relación VD/VI menor a 1. Árbol tráqueo-bronquial principal permeable. Pulmones sin imágenes de condensación ni nódulos mayores de 3 mm. Atelectasias subsegmentarias en lóbulos inferiores, medio y língula. No se observa derrame pleural. No se observa linfonodos mediastínicos aumentados de tamaño. Foco de enostosis en el cuerpo vertebral de T3. Nódulo subcutáneo dorsal izquierdo redondeado, de 27 mm.
IMPRESIÓN DIAGNÓSTICA: Examen sin evidencia de tromboembolismo pulmonar. Nódulo subcutáneo dorsal izquierdo.